Hallazgos: Arbol tráqueo bronquial permeable. Estructuras vasculares mediastínicas sin alteraciones salvo algunas placas calcificadas en las paredes aórticas. No se observa linfonodos mediastínicos aumentados de tamaño. Cámaras cardiacas de tamaño normal. Nódulo de 15 mm. de diámetro en el segmento basal posterior del lóbulo inferior derecho, de contorno lobulado bien definido. No se observa linfonodos mediastínicos aumentados de tamaño. Cámaras cardíacas de tamaño normal. Imagen sugerente de aumento de grosor de la pared del esófago proximal.
Impresión diagnóstica: Imagen sospechosa de engrosamiento de las paredes del esófago proximal. Nódulo de 15 mm. de diámetro en el lóbulo inferior derecho de naturaleza indeterminada, susceptible de ser estudiado con PET, estudio dinámico con contraste por Tomografía computada o punción percutánea.